Descripción de hallazgos: Masa central en el lóbulo inferior derecho vascularizada, que mide aproximadamente 62 x 54 mm, que invade y ocluye bronquio intermedio, determinando atelectasia completa de lóbulo medio y lóbulo inferior derecho. Se extiende al mediastino subcarinal desplazando estructuras vasculares, con plano de clivaje con venas pulmonares y arteria interlobar, Han aparecido pequeños focos de condensación peribroncovasculares asociado a nódulos centrolubulillares con morfología de árbol en brote, en zonas dependientes del lóbulo inferior izquierdo. Otra densidades tenues en vidrio esmerilado en el segmento posterior del lóbulo superior derecho. Leve pleural derecho. No se observa derrame pleural izquierdo. No se identifica nódulos pulmonares de aspecto sospechoso. Corazón de tamaño normal. Calcificación en arterias coronarias. Grandes vasos mediastínicos de trayecto y calibre normal. El tronco de la arteria pulmonar mide 27 mm. Ateromatosis aórtica. Linfonodo retroraqueal derecho de 8 mm. Pequeños nódulos tiroides hipodensos bilaterales. No se identifica lesiones óseas destructivas. Cambios degenerativos de la columna dorsal. Pequeña costilla cervical izquierda. Quiste renal derecho de 36 mm.
Impresión: Masa central del lóbulo inferior derecho de aspecto neoplásico, con compromiso endobronquial. Aparición de focos de condensación en lóbulo inferior izquierdo y densidad pulmonares en el lóbulo superior derecho, que puede ser origen inflamatorio o aspirativo. Resto sin cambios.